Descripción de hallazgos:
No se observa aparición de nódulos pulmonares. Escaso enfisema centro acinar y para septal. En ambos pulmones han aparecido algunas tenues densidades lineales y reticulares subpleurales que pueden representar manifestación inicial de enfermedad pulmonar intersticial ¿toxicidad a drogas?. Las estructuras vasculares mediastínicas no presentan alteraciones. No se observa linfonodos mediastínicos aumentados de tamaño. Cámaras cardíacas de tamaño normal.